Hallazgos: Examen técnicamente adecuado, con buena opacificación de la arteria pulmonar y sus ramas. No se observa defectos de llene en el árbol arterial pulmonar compatibles con trombos. El tronco de la arteria pulmonar mide 27 mm de diámetro. Cámaras cardiacas de tamaño conservado, con relación VD/VI < 1. Grandes vasos mediastínicos de trayecto y calibre conservado. Leve ateromatosis aórtica y en el origen de los vasos supraórticos. Se ha instalado un catéter venoso yugular izquierdo, con extremo distal en vena cava superior. Adenopatía paratraqueal inferior derecha de 11 mm, y adenopatía subcarinal de similar tamaño. Se ha desarrollado derrame pleural bilateral leve, sin signos de loculación y derrame pericárdico de leve cuantía. Engrosamiento pleural apical bilateral, sin cambios significativos. Árbol traqueo-bronquial principal permeable. Se ha instalado un tubo traqueal cuyo extremo distal se ubica a 34 mm de la carina. Progresión del compromiso pulmonar bilateral, caracterizado por mayor extensión y densidad de las opacidades, de modo que predomina la consolidación, comprometen también ambos lóbulos superiores y el lóbulo medio, persistiendo el compromiso casi completo de los lóbulos inferiores en los que se han agregado disminución de volumen, y leve retracción como signos de organización. Se ha instalado una sonda de alimentación cuyo extremo distal se ubica a nivel infradifragmático. Esqueleto torácico sin lesiones de aspecto agresivo, fracturas costales izquierdas consolidadas. Quiste hepático de 16 mm en el segmento IV, sin cambios.
Impresión: Examen sin evidencia de tromboembolismo pulmonar. Aumento de la densidad y la extensión de la opacidades pulmonares, con algunos signos de organización. Derrame pleural bilateral y derrame pericárdico leves. Adenopatías mediastínicas, sin cambios. El resto del estudio, sin cambios significativos.